Informe de TC de tórax

Hallazgos:
Examen técnicamente adecuado, con buena opacificación de la arteria pulmonar hasta sus ramas secundarias. No se observan defectos de llene en el árbol arterial pulmonar compatibles con trombos. Tronco de la arteria pulmonar de 19 mm de diámetro. Cámaras cardiacas de tamaño conservado, con relación VD/VI < 1. Mínimo derrame pericardico Grandes vasos mediastínicos sin nuevas alteraciones. No se observan linfonodos mediastínicos aumentados de tamaño. Árbol traqueo-bronquial principal permeable. Persiste moderado derrame pleural bilateral, asociado a atelectasia completa del LII y atelectasia casi total del LID. Se ha desplazado el tubo de drenaje pleural, con extremo distal en plano diafragmático. Esqueleto torácico sin lesiones de aspecto agresivo.

Impresión:
Examen sin evidencias de tromboembolismo pulmonar. Moderado derrame pleural bilateral, asociado a atelectasia de ambos lóbulos inferiores. Desplazamiento del tubo de drenaje pleural izquierdo. Resto de examen sin cambios respecto a estudios previos.